Informe de TC de tórax
Descripción de hallazgos: Válvula aórtica presenta calcificación severa, que se extiende a la fibrosa mitro aórtica. Diámetros aproximados de la raíz aórtica: Anillo: 24 mm. Senos: 33 mm. Unión seno tubular 30 mm. Aorta ascendente tubular mide 42 mm a nivel de arteria pulmonar. Arco aórtico de calibre normal, con origen convencional de los troncos supraaórticos. Calcificación leve de la aorta ascendente, y el arco aórtico. Arteria pulmonar de calibre normal. Calcificación coronaria leve. Pericardio fino y sin derrame. No hay contacto directo de estructuras cardio vasculares mayores con la cara posterior del esternón. Tráquea y bronquios principales permeables, pulmones insuflados, sin imagen de condensación ni nódulos. No se demostró lesiones óseas destructivas.
Impresión: Esclerosis calcificada severa de la válvula aórtica. Calcificación leve de aorta ascendente y arco aórtico. Dilatación de aorta ascendente con diámetro máximo 42mm.